TC de tórax
Antecedentes: Estenosis aórtica severa.
Descripción de hallazgos: Válvula aórtica tricúspide, con calcificación valvular, presenta un valor de calcio score estimado en 746 UA. Las medidas de la raíz aórtica son las siguientes: Anillo valvular aórtico: Diámetro mayor 22 mm. Diámetro menor 18 mm. Diámetro promedio 20 mm. Perímetro 6,38 cm. Área 3,06 cm². Distancia del anillo aórtico a arteria CD de 12 mm. Distancia del anillo aórtico a arteria CI de 11 mm. Distancia del anillo aórtico a la unión sino tubular 20 mm. Seno de Valsalva 26 x 27 x 28 mm. Unión sino tubular 26 x 26 mm. Ángulo de mejor proyección de trabajo LAO 23 CRAN 13. No se identifican calcificaciones que protruyan en el plano del anillo valvular ni en el tracto de salida. Diámetros de la aorta torácica. Aorta tubular ascendente 24 x 33 mm. Aorta ascendente de distal 33 x 31 mm. Cayado aórtico 28 x 31 mm. Istmo aórtico 24 x 27 mm. Aorta descendente proximal 29 x 26 mm. Aorta descendente distal 22 x 23 mm. Calcificaciones grado 1 en cayado y aorta descendente, con placas de ateroma hipodensas de superficie algo irregulares. Elongación grado 1 de aorta descendente. Troncos supraaórticos de configuración habitual. En particular, la arteria subclavia izquierda presenta una placa hipodensa que determina estenosis moderada (cercana al 50%). carótidas comunes permeables, con algunas placas mixtas sin estenosis significativas en los segmentos visibles. Arteria subclavia derecha con algunas placas ateromatosas mixtas, sin estenosis significativa. Oclusión proximal de la arteria vertebral derecha, con placa parcialmente calcificada. Arteria pulmonar de 28 mm. Calcificaciones en arterias coronarias, stent en DA. Corazón de tamaño y grosor parietal normales, presenta un diámetro de fin de diástole de 45 mm, la pared septal mide 11 mm de espesor y la pared lateral 8 mm. Aurícula izquierda de 26 cm². Aorta abdominal medidas: Aorta abdominal suprarrenal 18 x 22 mm, aorta abdominal infrarrenal de 14 x 17 mm. Calcificación grado 1. Elongación grado 1. Ramas de la aorta abdominal: Ateromatosis parcialmente calcificada en origen de ambas arterias renales, que determina estenosis cercana al 50% a derecha y cercana al 70% a izquierda. Tronco celíaco, arteria mesentérica superior y mesentérica inferior permeables y de calibre normal, con algunas calcificaciones en su origen, sin estenosis significativas.. Ejes íleo femorales Derecho (diámetro mínimo). Arteria ilíaca común derecha de 12 x 13mm. Grado calcificación 1. Elongación 0. Arteria ilíaca externa derecha de 6,1 x 7 mm. Grado calcificación 0. Elongación 1. Arteria femoral común derecha de 7,2 x 7,6 mm. Grado calcificación 1. Elongación 0. Izquierdo (diámetro mínimo). Arteria femoral común izquierda 8,8 x 10mm. Grado calcificación 1. Elongación 1. Ilíaca externa izquierda 5,8 x 6,1mm. Grado calcificación 0. Elongación 1. Arteria femoral común izquierda 5,8 x 6,3mm. Grado calcificación 1. Elongación 0. Esquema pulmonar sin foco de condensación. Nódulo pulmonar aislado en lóbulo inferior derecho de 5 mm, estable respecto del control de octubre del 2018. Trazas enfisema pulmonar. Nefrolitiasis puntiforme izquierda. Fractura por insuficiencia con acuñamiento anterior de cuerpos vertebrales dorsolumbares.
Impresión diagnóstica: Esclerosis valvular aórtica. Accesos vasculares en ejes íleo femorales de amplitud suficiente en forma bilateral (mayores a 5,5 mm). Ateromatosis aortocoronaria, con algunas placas irregulares en cayado aórtico y aorta descendente. Estenosis cercana al 50% en arteria subclavia izquierda. Estenosis al menos moderada de arterias renales, mayor a izquierda (cercana a 70%) Oclusión proximal de la arteria vertebral derecha.